TC de tórax

Descripción de hallazgos:
Árbol tráqueo-bronquial principal de calibre normal y permeable. Pulmones bien insuflados, sin condensación ni nódulos. No hay derrame pleural ni neumotórax. Aorta toráxica, troncos arteriales supra aorticos y arteria pulmonar de calibre normales y permeables. Corazón de tamaño normal, sin derrame pericardico. No se observa linfonodos mediastínicos mayores a 10 mm. Se observa gran lesión lítica expansiva que involucra cuerpo vertebral de T12, su apófisis transversa, pedículo y lamina derechos y pedículo izquierdo, ademas del aspecto medial del arco posterior de la duodécima costilla derecha , hay destrucción difusa de cortical, y pérdida de altura del cuerpo vertebral. Se identifica rasgo de fractura en el plano sagital oblicuo. Resto de cuerpos vertebrales de morfología normal, sin evidencias de lesiones traumáticas ni destructivas en estas proyecciones. Alineamiento del muro posterior conservado. Espacios intervertebrales de amplitud normal.

Impresión diagnóstica:
Lesión lítica de naturaleza agresiva de T12 con fractura en hueso patológico. Hay extensión del compromiso a duodécima costilla derecha. Se sugiere estudio con RM para mejor caracterización.